Hallazgos:
Vía aérea principal permeable, engrosamiento parietal bronquial difuso. Enfisema pulmonar paraseptal sustancial y centrolobulillar moderado. Focos de vidrio esmerilado que comprometen el segmento posterior del lóbulo superior derecho y gran parte del lóbulo inferior derecho, que no estaban presentes en estudio previo. No se observa focos de condensación.. Derrame pleural bilateral, leve a derecha y moderado a izquierda. Atelectasia parcial del lóbulo inferior izquierdo. Nódulos pulmonares calcificados en lóbulos superiores, benignos. Nódulo pulmonar espiculado con retracción de la cisura mayor en el segmento superior del lóbulo inferior izquierdo, de aproximadamente 15 mm (11 mm en examen previo). Escasa representación de las venas yugular interna derecha, braquiocefálica derecha y parte de la vena cava superior, con colaterales venosas en la pared torácica, posiblemente secuelas de trombosis. Restantes vasos mediastínicos permeables. Aorta tortuosa y dilatada, con extenso compromiso ateromatoso calcificado y no calcificado, así como de los troncos supraaórticos, con múltiples placas de superficie ulcerada en la porción descendente. Dilatación sacular del arco aórtico de hasta 41 mm. Dilatación de la aurícula izquierda. No se observa trombos intracavitarios. Aumento de grosor de la pared del VI. Calcificaciones coronarias y en los velos de la válvula aórtica. No se observa derrame pericárdico. Linfonodos supraclaviculares y axilares aumentados de tamaño hasta 18 mm. Alteración difusa de la densidad ósea, en contexto de nefropatía crónica. Extremo de catéter en vena cava inferior. Signos de nefropatía crónica y quistes renales bilaterales.

Impresión:
Nódulo pulmonar sospechoso de lesión neoplásica en el lóbulo inferior izquierdo, de mayor tamaño. Derrame pleural bilateral mayor a izquierda. Vidrio esmerilado pulmonar derecho, que puede ser de origen inflamatorio - infeccioso. Enfisema pulmonar. Ateromatosis aortocoronaria, con placas de aspecto vulnerable en aorta descendente. Aneurisma sacular del arco aórtico. Hipertrofia ventricular izquierda. Dilatación de la aurícula izquierda. Signos de valvulopatía aórtica.